Tomografía computada de tórax

Hallazgos:
Marcado artefacto de movimiento mayor hacia las bases pulmonares y opacificación subóptima a nivel del tronco de la arteria pulmonar, lo que limita la evaluación. En este contexto no se identifican defectos de llene categóricos compatibles con tromboembolismo pulmonar en ramas principales y segmentarias. Tronco de la arteria pulmonar de 28 mm de diámetro. Cámaras cardiacas de tamaño conservado, con relación VD/VI < 1. Calcificaciones en vasos coronarios. Aorta torácica de calibre normal, con calcificaciones en el arco y aorta descendente. No se observan linfonodos mediastínicos aumentados de tamaño. Mínimo líquido pericárdico. Leve derrame pleural izquierdo. Árbol traqueo-bronquial principal permeable. Pulmones sin imágenes de condensación ni nódulos sospechosos. Pequeñas opacidades nodulares centrolobulillares peribronquiales en el segmento posterior del lóbulo superior derecho. Estómago no distendido, de pared no evaluable, con ascenso intratorácico de gran parte del fondo gástrico asociado a atelectasia casi completa del lóbulo inferior izquierdo. Atelectasias subsegmentarias basales derechas. Esqueleto torácico sin lesiones agresivas evidentes. Secuelas de fractura de arcos costales izquierdos. En cortes visibles de abdomen se identifican signos de atrofia renal bilateral, pequeños cálculos intravesiculares, sobre distensión vesicular y dilatación de la vía biliar extra hepática de hasta 9 mm, divertículos colónicos, signos de daño hepático crónico con realce heterogéneo del parénquima y várices esofágicas.

Impresión:
Estudio subóptimo para tromboembolismo pulmonar, no identificando trombos en estas condiciones. Opacidades nodulares centrolobulillares en lóbulo superior derecho de aspecto inflamatorio infeccioso. Puede corresponder a una bronquiolitis infecciosa. Derrame pleural izquierdo leve y mínimo pericárdico. Ateromatosis aortocoronaria. Gran hernia hiatal con ascenso de parte del estómago. Atrofia renal bilateral, colecistolitiasis, dilatación de la vesícula y vía biliar, divertículos colónicos y signos daño hepático crónico.